Informe de TC de tórax
Descripción de hallazgos: Arbol tráqueo bronquial principal permeable. En el segmento anterior del lóbulo superior derecho se observa una opacidad focal redondeada de aproximadamente 11 mm. de diámetro, de contornos solo parcialmente definidos. Finas bandas atelectásicas en los lóbulos inferiores. No se observa derrame pleural. No se observa linfonodos mediastínicos aumentados de tamaño. Cámaras cardíacas de tamaño normal.
Impresión: Opacidad focal del lóbulo superior derecho. Puede corresponder a un proceso inflamatorio focal. Se sugiere control precoz para ver evolución y en caso de persistencia considerar la posibilidad de correlación histológica.